Tomografía computada de tórax

Hallazgos:
Artefacto de movimiento que limita la calidad este estudio. Estas condiciones: Árbol traqueo-bronquial principal permeable. Algunas bronquiectasias y bronquiolectasias por tracción en el segmento superior del lóbulo inferior derecho donde se identifican dos nódulos calcificados, benignos. No se observa imágenes de condensación. Opacidades reticulares bibasales que pueden estar en el contexto hipoventilatorio. Superficies pleurales y pericardio sin alteraciones. Corazón de tamaño normal. Grandes vasos mediastínicos de trayecto y calibre normales. Placas ateroma parcialmente calcificados del arco aórtico, de los vasos supraaórticos y de las arterias coronarias. No se observan linfonodos mediastínicos aumentados de tamaño. Espondilosis dorsal. Dos nódulos tiroideos izquierdos hipodensos de hasta 8 mm.

Impresión:
Bronquiectasias derechas. Ateromatosis aortocoronaria y de vasos supraaórticos. Nódulos tiroideos izquierdos que se sugiere estudiar de forma dirigida.